Tomografía computada de tórax

Hallazgos:
Aorta torácica de calibre conservado en todos sus segmentos torácicos. Presenta placas de ateroma parcialmente calcificadas, algunas de ellas con úlceras profundas. Troncos supraaórticos de calibre normal, con placas de ateroma no significativas, permeables. La arteria vertebral izquierda nace directamente del cayado aórtico, como variante constitucional. Arteria pulmonar y sus ramas adecuadamente opacificadas, sin defectos de llene que sugieran trombos. Tronco de la arteria pulmonar de 29 mm de diámetro, normal. Cámaras cardiacas de tamaño conservado, con relación VD/VI < 1. Calcificaciones en arterias coronarias. No se observa adenopatías hiliares. Linfonodos mediastínicos de hasta 10 mm. Superficies pleurales y pericardio sin alteraciones. No hay derrame pleural. Árbol traqueo-bronquial principal permeable. Pulmones adecuadamente insuflados, sin imágenes de condensación. Pequeño nódulo de aproximadamente 4 mm en el segmento apical del LII (im 120). Mínimo enfisema paraseptal apical. Esqueleto torácico sin lesiones traumáticas ni infiltrativas evidentes.

Impresión:
Ateromatosis aortica, coronaria y de vasos supra-aórticos, con placas ulceradas en aorta descendente. Pequeño nódulo pulmonar derecho. Mínimo enfisema pulmonar.